TC de tórax

Hallazgos:
Árbol tráqueo-bronquial principal permeable. Grandes vasos mediastínicos de trayecto y calibre normal. Pulmones bien insuflados, sin imágenes de condensación. Nódulo pulmonar calcificado en segmento superior de LII, de aspecto benigno. Nódulos subpleurales a izquierda de aspecto benigno. Bandas atelectásicas bibasales No se observa derrame pleural. No se observa linfonodos mediastínicos aumentados de tamaño. Corazón de tamaño normal. Cambios post quirúrgicos en esófago distal.

Impresión diagnóstica:
Estudio sin evidencia de diseminación en tórax. Atelectasias subsegmentarias.